Hallazgos: Árbol tráqueo-bronquial principal permeable. Grandes vasos mediastínicos de trayecto y calibre normal. Calcificaciones parietales aórticas y en arterias coronarias. Imágenes aisladas de enfisema centrolobulillar. Pequeños nódulos pulmonares calcificados de aspecto benigno. Nódulo sólido de 4 mm en el lumen de un bronquio subsegmentario anterior del lóbulo superior izquierdo Calcificaciones en el plano valvular aortico. Pulmones bien insuflados, sin imágenes de condensación. No se observa derrame pleural. No se observa linfonodos mediastínicos aumentados de tamaño. Corazón de tamaño normal.
Impresión diagnóstica: Nódulo en íntima relación con un bronquio subsegmentario en el LSI, de naturaleza indeterminada. Se sugiere controlar en 3 meses.